TC de tórax

Descripción de hallazgos:
Aorta torácica de trayecto y calibre normales, presenta numerosas placas de ateroma parcialmente calcificadas, marginales, predominantemente en cayado, torácica descendente y troncos supra-aórticos, algunas de superficie irregular en el arco. No se observa hematomas parietales ni flap de disección. Troncos supraaórticos permeables y de calibre conservado. El tronco de la arteria pulmonar mide 24 mm. Corazón de tamaño normal. Ateromatosis cálcica de la arteria descendente anterior. Leve cantidad de líquido pericárdico. Derrame pleural derecho leve. Adenopatías cervicales inferiores derechas, mediastínicas a nivel paratraqueal derecho superiores e inferiores, subcarinales y periesofágicas bilaterales de hasta 21 mm. Adenopatías hiliares derechas dispuestas en conglomerado, constituyendo una masa que se extiende al lóbulo inferior derecho por rodeando y estenosando las estructuras broncovasculares de dicho lóbulo, especialmente la arteria pulmonar para el segmento basal posterior. Árbol tráqueo-bronquial principal permeable, con secreciones en el bronquio fuente izquierdo y en la carina. Moderado enfisema paraseptal y centrolobulillar de predominio en lóbulos superiores. Foco de condensación masiforme en el lóbulo inferior derecho que afecta predominantemente los segmentos superior, basal lateral y basal posterior, de aspecto heterogéneo, con áreas hipodensas en su interior, que posiblemente correspondan a necrosis, mide aproximadamente 7 cm en su eje mayor en el plano axial. Engrosamiento del intersticio axial y formación de septos en el pulmón derecho, especialmente en el lóbulo inferior.. No se identifica nódulos pulmonares mayores de 5 mm. Glándula tiroides aumentada de tamaño, con nódulos bilaterales de hasta 14 mm a derecha. Esqueleto torácico sin lesiones traumáticas ni infiltrativas evidentes.

Impresión diagnóstica:
Masa pulmonar del lóbulo inferior derecho asociada a adenopatías mediastínicas bilaterales e hiliares ipsilaterales, de aspecto neoplásico, con las características descritas. Leve derrame pleural derecho. Compromiso intersticial pulmonar derecho, que puede corresponder a edema o linfangitis. Enfisema pulmonar. Ateromatosis aorto-coronaria. Bocio nodular.